TC de tórax

Descripción de hallazgos:
Árbol tráqueo-bronquial principal permeable. Grandes vasos mediastínicos de trayecto y calibre normal. Pulmones bien insuflados, sin imágenes de condensación. Nódulo adosado a la cisura menor, que mide 7 mm en el segmento anterior del LSD. Nódulo plano adosado a la cisura en el segmento anteromedial del LII. No se observa derrame pleural. No se observa linfonodos mediastínicos aumentados de tamaño. Corazón de tamaño normal.

Impresión diagnóstica:
Examen sin evidencia de nódulos pulmonares sospechosos. Nódulos adosados a la cisura compatibles con linfonodos.